TC de tórax

Hallazgos:
Árbol traqueo-bronquial principal permeable. Leve engrosamiento difuso de las paredes bronquiales. No se observa imágenes de condensación. Pequeños nódulos sólidos menores de 4 mm en el segmento lateral del lóbulo medio (imágenes 149, 197 y 203). Opacidad en vidrio esmerilado peribroncovascular en el segmento inferior del lóbulo superior derecho, inespecífica. Mínimo enfisema centrolobulillar. Atelectasias subsegmentarias en lóbulos medio e inferiores. Superficies pleurales y pericardio sin alteraciones. Corazón de tamaño normal, con leve hipertrofia biauricular. Grandes vasos mediastínicos de trayecto y calibre normales. Placas mixtas en el arco aórtico, algunas de ellas ulceradas, posterior a la emergencia de los troncos supraaórticos y sin estenosis significativas. No se observan linfonodos mediastínicos aumentados de tamaño. Esqueleto torácico sin lesiones traumáticas ni infiltrativas evidentes.

Impresión:
Opacidad en vidrio esmerilado en el segmento inferior del lóbulo superior derecho, inespecífica. Considerar origen inflamatorio/infeccioso y proliferativo dentro de otras posibilidades. Se sugiere controlar. Pequeños nódulos pulmonares de naturaleza indeterminada. Mínimo enfisema centrolobulillar. Ateromatosis mixta del arco aórtico, con algunas placas ulceradas.